Tomografía computada de tórax
Hallazgos: Examen técnicamente adecuado, con buena opacificación de la arteria pulmonar y sus ramas. Se observan defectos de llene en el árbol arterial pulmonar compatibles con trombos en segmento anterior del lóbulo superior izquierdo y en segmento lingular superior. Tronco de la arteria pulmonar de 30 mm de diámetro. Cámaras cardiacas de tamaño conservado, con relación VD/VI < 1. Grandes vasos mediastínicos sin alteraciones. No se observan linfonodos mediastínicos aumentados de tamaño. Superficies pleurales y pericardio sin alteraciones. Árbol traqueo-bronquial principal permeable. Pulmones adecuadamente insuflados, sin imágenes de condensación ni nódulos. Esqueleto torácico sin lesiones.
Impresión diagnóstica: Tromboembolismo pulmonar agudo segmentario en lóbulo superior izquierdo, sin signos de sobrecarga ventricular derecha.